HALLAZGOS:
Examen limitado por artefacto de movimiento dado condición de la paciente. Examen técnicamente con buena opacificación de la arteria pulmonar y sus ramas segmentarias. No se observan defectos de llene en el árbol arterial pulmonar principal y sus ramas segmentarias compatibles con trombos. Tronco de la arteria pulmonar de 24 mm de diámetro. Cámaras cardiacas de tamaño conservado, con relación VD/VI < 1. Grandes vasos mediastínicos de trayecto y calibre conservados, con placas calcificadas aórticas. Linfonodos mediastínicos aumentados en número, el de mayor tamaño paratraqueal derecho de hasta 10 mm, sin cambios significativos. Árbol traqueo-bronquial principal permeable, con bronquiectasias cilíndricas basales derechas. Atelectasias subsegmentarias bibasales sin variación significativa. Persiste el engrosamiento insterticial peribroncovascular y periférico, en examen actual de mayor cuantía hacia las bases, con leve mayor compromiso de opacidades en vidrio esmerilado difuso peribroncovascular y leve - moderado mosaico. Opacidades reticulares finas de predominio basal y periférico asociado a bronquiectasias por tracción, sin cambios. Resto del examen sin cambios significativos.

IMPRESIÓN DIAGNÓSTICA:
Examen sin evidencias de tromboembolismo pulmonar. Leve progresión de los signos de edema pulmonar intersticial. Enfermedad pulmonar intersticial con elementos de fibrosis.